DESCRIPCIÓN DE HALLAZGOS: Vía aérea principal permeable. Persiste estenosis de la tráquea superior, con un diámetro mínimo luminal de 5 mm a nivel de las clavículas. Derrame pleural derecho moderado loculado en el lóbulo superior, con discreto realce de las hojas pleurales en la base. Atelectasia completa del lóbulo inferior derecho. No se identifica nódulos pulmonares sospechosos. Grandes vasos del mediastino permeables y de calibre conservado. Fístula arteriovenosa en la región braquial superior derecha. No se observa adenopatías mediastínicas según criterio de tamaño. Corazón aumentado de tamaño y con aumento de grosor de las paredes del VI hasta 18 mm. Calcificaciones coronarias y en la pared de la aorta. Alteración difusa de la densidad ósea, en contexto de nefropatía crónica. Ausencia de apófisis espinosas dorsales medias y cambios de aspecto postquirúrgico en las partes blandas de la región dorsal posterior.
IMPRESIÓN: Derrame pleural derecho loculado y con algunos caracteres de exudado. Cardiomegalia. Hipertrofia ventricular izquierda. Ateromatosis aortocoronaria. Estenosis traqueal superior.